TOMOGRAFÍA COMPUTADA DE TÓRAX

DESCRIPCIÓN DE HALLAZGOS:
Vía aérea principal permeable. Opacidades en vidrio esmerilado parcheados peribroncovasculares en el lóbulo inferior derecho. Opacidades en banda en los lóbulos superiores. Nódulo sólido subpleural de 15 mm en el segmento basal lateral del lóbulo inferior derecho. No se identifica derrame pleural. Engrosamiento pleural liso basal posterior derecho de 4,5 mm de espesor. Disminución de calibre e hipodensidad de las venas yugulares internas y braquiocefálicas, así como de la vena cava superior distal, no superan los 4 mm de diámetro. Venas subclavias y vena cava superior proximal permeables y de calibre conservado. Dilatación del cayado de la vena ácigos. Colaterales venosas en el mediastino superior. Imagen lineal hipodensa en la bifurcación de las ramas segmentarias basales anterior y lateral del lóbulo inferior derecho (imagen 179). Aorta permeable de calibre normal. Corazón de tamaño normal, no se observa derrame pericárdico. Linfonodos de tamaño normal. Alteración difusa de la densidad ósea, compatible con nefropatía crónica. Riñones multiquísticos, con calcificaciones. Extremo de catéter en vena cava inferior.

IMPRESIÓN DIAGNÓSTICA:
Signos de trombosis venosa crónica yugular interna y braquiocefálica bilateral y de vena cava superior distal. Focos de vidrio esmerilado del lóbulo inferior derecho, posiblemente de origen inflamatorio y infeccioso. Imágenes lineales hipodensas en ramas segmentarias del lóbulo inferior derecho, que pueden corresponder a trombos o a artefacto de flujo. Nódulo pulmonar del lóbulo inferior derecho, de naturaleza indeterminada. Engrosamiento pleural basal derecho. Adenopatía paratraqueal inferior derecha.